TC DE TÓRAX

HALLAZGOS:
Examen técnicamente adecuado, con buena opacificación de la arteria pulmonar y sus ramas. Persiste defecto de llenado en bifurcación de arterias para el segmento anterior de lóbulo superior derecho, de menor tamaño. No se han agregado otros defectos de llenado compatibles con trombos. Tronco de la arteria pulmonar de 27 mm de diámetro. Cámaras cardiacas de tamaño conservado, con relación VD/VI menor a 1. No se observa derrame pericárdico. Resolución del derrame pleural derecho. Persiste leve a moderado derrame pleural izquierdo, de menor cuantía. Árbol traqueo-bronquial principal permeable. Persisten las opacidades en vidrio esmerilado y bandas pleuroparenquimatosas bibasales residuales, sin variación significativa. Leve enfisema centrolobulillar. Catéter venoso central derecho con extremo distal en vena cava superior. Sonda enteral avanzada a abdomen. Resto sin cambios.

IMPRESIÓN DIAGNÓSTICA:
Trombo en arteria pulmonar segmenaria de lóbulo superior derecho de leve menor tamaño. No se han agregado otros trombos ni signos de sobrecarga ventricular. Resolución del derrame pleural derecho y disminución del derrame pleural izquierdo. Resto sin cambios.